Tomografía computada de tórax

Hallazgos:
La imagen de trombo de ambas ramas principales de la arteria pulmonar no presenta cambios. Completa oclusión de las ramas de los lóbulos inferiores, con vascularización a través de arterias bronquuiales dilatadas. Trombo no oclusivo en el tronco anterior de la arteria pulmonar derecha. La arteria interlobar derecha presenta una estenosis en su tercio proximal, aproximadamente a 2 cm de su origen, con un lumen de aproximadamente 3 mm, en una longitud no mayor de 2 mm. Posterior a ella, la arteria para el lobulo medio se observa de calibre normal y permeable. El tronco de la arteria pulmonar principal mide 33 mm. Corazón aumentado de tamaño a expensas principalmente de las cavidades derechas. Hipertrofia ventricular derecha. La relación VD-VI es mayor de 1. Persiste la imagen de trombo en aurícula y ventrículo derecho. Desviación paradojal del septum interventricular al lado izquierdo. Aumento de calibre de las venas cavas especialmente vena cava inferior con reflujo que se extiende hacia las venas hepáticas. Leve derrame pleural bilateral. Ha disminuido con respecto a examen previo, Patrón de atenuación en mosaico en el parénquima pulmonar. Ha disminuido de tamaño el foco de condensación en el segmento apico posterior del lóbulo superior izquierdo

Impresión:
Hallazgos compatibles con tromboembolismo pulmonar crónico. Signos de sobrecarga ventricular derecha e hipertensión pulmonar Trombos intracavitarios en aurícula y ventrículo derecho.